TC de tórax
Descripción de hallazgos: Válvula aórtica tricuspídea, con algunas calcificaciones en los velos. La aorta torácica presenta en todos sus segmentos calibre conservado, sin identificar flap de disección. Tampoco hematoma parietal. El cayado aórtico presenta algunas placas hipodensas protruyentes al lumen en su aspecto superior y posterior. La aorta descendente torácica presenta pequeñas placas ateromatosas parcialmente calcificadas, sin signos de complicación aguda actual. Troncos supraaórticos permeables en el origen. El origen de la arteria subclavia izquierda presenta placas no calcificadas con pequeña ulceración, concéntricas, lo que en su totalidad determina estenosis menor al 25%. Tronco de la arteria pulmonar de 24 mm de diámetro. No se identifica adenopatías mediastínicas. Corazón de tamaño aumentado, por dilatación de la aurícula izquierda. Árbol traqueo-bronquial principal permeable. Pulmones sin imágenes de condensación. Opacidades en vidrio esmerilado pulmonares bibasales, que pueden ser hipoventilatorias. No se observa nódulos pulmonares de carácter sospechoso. Tampoco derrame pleural. Esqueleto torácico sin lesiones destructivas.
Impresión: Ateromatosis aórtica y de troncos supraaórticos, con algunas placas de aspecto vulnerable, la mayor en el arco aórtico. Dilatación aurícula izquierda.